Hallazgos: Árbol traqueo-bronquial principal permeable. Ascenso del hemidiafragma izquierdo. Compromiso intersticial bilateral difuso caracterizado por engrosamiento septal, bronquiectasias y bronquielectasias por tracción en relación a fino retículo intralobulillar y vidrio esmerilado, de distribución periférica y peribroncovascular, más acentuado hacia las bases, con algunos focos aislados de panal bibasales. No se identifica imágenes de condensación ni nódulos sospechosos. Superficies pleurales sin alteraciones. Corazón de tamaño normal. Esclerosis cálcica valvular aórtica. Calcificación coronaria de la arteria descendente anterior. Tronco de la arteria pulmonar mide 33 mm. No se observa derrame pericárdico. Placas de ateroma calcificadas parietales en la aorta descendente. Adenopatías paratraqueales inferiores, subcarinales, subaórticas e hiliares izquierdas de hasta 13 mm. Esqueleto torácico sin lesiones traumáticas ni infiltrativas evidentes.
Impresión: Enfermedad pulmonar difusa fibrótica, compatible con neumonia por hipersensibilidad en etapa crónica, asociado a signos de hipertensión pulmonar. Adenopatías mediastínicas. Ateromatosis aortocoronaria.